TC de tórax

Hallazgos:
Árbol traqueo-bronquial principal permeable. No se identifican imágenes de consolidación ni han aparecido nódulos pulmonares sospechosos. Superficies pleurales y pericardio sin alteraciones. Grandes vasos mediastínicos de calibre y trayecto conservados. Corazón de tamaño normal. No se identifican linfonodos mediastínicos ni axilares aumentado de tamaño. Esqueleto torácico sin lesiones óseas traumáticas ni destructivas evidentes.

Impresión:
Estudio sin evidencia diseminación torácica de primario conocido.